Tomografía computada de tórax
Hallazgos: Árbol tráqueo-bronquial principal permeable. Grandes vasos mediastínicos de trayecto y calibre normal. Pulmones bien insuflados. Múltiples signos fibróticos caracterizados por retículo periférico y bronquioloectasias por tracción de distribución mayor hacia las bases. No hay clara panalización. Aparición de imágenes de vidrio esmerilado mayor en los segmentos basales, lóbulo medio y língula. Condensación que persiste de similar tamaño en segmento basal posterior y lateral del lóbulo inferior derecho. No se observa derrame pleural. No se observa linfonodos mediastínicos aumentados de tamaño. Corazón de tamaño normal.
Impresión: Enfermedad pulmonar difusa, con elementos fibróticos, sin patrón UIP. Presencia de nuevo vidrio esmerilado mayor en los segmentos basales y condensación persistente. Considerar sobreinfección o reagudización de su patología de base.